Informe de TC de tórax

Hallazgos:
Vía aérea principal permeable. Respecto a examen del 8 de mayo del 2013 ha disminuido la densidad de las áreas de relleno alveolar centrales de predominio en lóbulos superiores, actualmente es en “vidrio esmerilado”, no se ha agregado nuevas lesiones. Persiste condensación atelectásica de los segmentos basales bilaterales, mayor a derecha. Leve derrame pleural derecho y laminar izquierdo. No se observa neumotórax. Grandes vasos mediastínicos de trayecto conservados. El tronco de la arteria pulmonar mide 30 mm. Corazón de tamaño normal. No se observa linfonodos mediastínicos aumentados de tamaño.

Impresión:
Disminución de áreas de relleno alveolar respecto a examen previo, que en el contexto clínico de la paciente sugieren hemorragia alveolar reciente. Focos de condensación atelectasicos basales bilaterales, mayor a derecha, estables. Leve derrame pleural derecho y laminar izquierdo.